TOMOGRAFÍA COMPUTADA DE TÓRAX

DESCRIPCIÓN DE HALLAZGOS:
Árbol traqueo-bronquial principal permeable. Pulmones adecuadamente insuflados, sin imágenes de condensación. Pequeño nódulo menor de 2 mm en el segmento anterior del LSD (imagen 82), inespecífico. Superficies pleurales y pericardio sin alteraciones. Corazón de tamaño normal. Grandes vasos mediastínicos de trayecto y calibre normales. No se observan linfonodos mediastínicos aumentados de tamaño. Leve espondilosis dorsal, sin lesiones óseas destructivas ni infiltrativas.

IMPRESIÓN DIAGNÓSTICA:
Pequeño nódulo del LSD inespecífico.